Tomografía computada de tórax

Hallazgos:
Tráquea y bronquios principales permeables y de calibre normal. En el parénquima pulmonar no se observan nódulos. Pequeña condensación subpleural en el segmento superior del lóbulo inferior derecho, inespecífica. Banda atelectásica basal izquierda. No se observa derrame pleural. En el mediastino los grandes vasos presentan configuración y calibre conservado. Ateromatosis aórtica. Corazón de tamaño normal. Ateromatosis de arterias coronarias. Linfonodos mediastínicos de tamaño normal.

Impresión:
Pequeña condensación subpleural en el lóbulo inferior derecho, inespecífica. Banda atelectásica basal izquierda. Ateromatosis aórtica y de arterias coronarias.